Informe de TC de tórax

Hallazgos:
El árbol traqueobronquial principal se observa permeable. Las estructuras vasculares mediastínicas no presentan alteraciones. No se observan linfonodos mediastínicos aumentados de tamaño. No se observa focos de condensación. Pequeño nódulo de 3 mm en el segmento superior del lobulo inferior izquierdo, adosado a la superficie pleural. No se observa derrame pleural.